Descripción de hallazgos:
Vía aérea principal permeable. No se observa imágenes de condensación. Algunos nódulos pulmonares calcificados, benignos. Opacidad nodular de 3 mm paracisural en el segmento superior del lóbulo inferior izquierdo. No se observa derrame pleural. Grandes vasos mediastínicos de trayecto y calibre conservado. Corazón de tamaño normal. No se observa linfonodos mediastínicos aumentados de tamaño.

Impresión:
Opacidad nodular paracisural izquierda, que pudiera corresponder a linfonodo intrapulmonar.